Tomografía computada de tórax
Descripción de hallazgos: Árbol tráqueo-bronquial principal permeable. Pulmones bien insuflados, sin imágenes de condensación ni nódulos sospechosos. No se observa derrame pleural ni neumotórax. No se observa linfonodos mediastínicos aumentados de tamaño. Timo visible, sin nódulos y áreas quísticas. Grandes vasos mediastínicos de trayecto y calibre normal, permeables.. Corazón de tamaño normal. Pericardio sin alteraciones. No se observan lesiones óseas.
Impresión: Examen sin evidencias de traumatismo torácico.